Informe de TC de tórax
Descripción de hallazgos: Examen técnicamente limitado por artefactos de movimiento que limita la evaluación del árbol arterial pulmonar. En estas condiciones no se observan defectos de llene en el árbol arterial pulmonar compatibles con trombos. Tronco de la arteria pulmonar de 38 mm de diámetro. Cardiomegalia con aumento de tamaño biauricular. Ventrículos con relación VD/VI < 1. Grandes vasos mediastínicos sin alteraciones. Ateromatosis calcificada en aorta y vasos coronarios. No se observan linfonodos mediastínicos aumentados de tamaño. Superficies pleurales y pericardio sin alteraciones. Árbol traqueo-bronquial principal permeable. El nivel de mayor estenosis que mide 9 x 7 mm en sus diámetros transverso y anteroposterior, respectivamente, ubicado a 95 mm de la carina. Foco de condensación mal definido en el segmento basal posterior y lateral del lóbulo inferior izquierdo. Atelectasias subsegmentarias de las áreas de mayor de calibre de los lóbulos superiores e inferiores. Leves cambios degenerativos columna dorsal. No se observan rasgos de fractura costal categóricos. Suturas de esternotomía continuos. Prótesis valvulares aórtica y mitral. Hígado con múltiples lesiones en hipodensas.
Impresión diagnóstica: Examen técnicamente limitado sin evidencias de tromboembolismo pulmonar. Hallazgos descritos son atípicos para neumonía por covid-19. Foco de condensación basal del lóbulo inferior izquierdo de probable origen inflamatorio infeccioso. Dilatación del tronco de la arteria pulmonar. Cardiomegalia. Ateromatosis aortocoronaria. Lesiones hipodensas hepáticas cuya caracterización no se puede completar en este protocolo de estudio.